Informe de TC de tórax

Hallazgos:
Examen técnicamente adecuado, con buena opacificación de la arteria pulmonar y sus ramas. No se observan defectos de llene en el árbol arterial pulmonar compatibles con trombos. Tronco de la arteria pulmonar de 22 mm de diámetro. Grandes vasos mediastínicos sin alteraciones. Cámaras cardiacas de tamaño conservado, con relación VD/VI < 1. Ateromatosis aórtica y de arterias coronarias. Árbol traqueo-bronquial principal permeable. Contenido mucoso en el bronquio fuente derecho. En el parénquima pulmonar destacan opacidades reticulares periféricas, con gradiente ápico basal, asociado a bronquiolectasias y bronquiectasias por tracción, mayor en el lóbulo inferior derecho, el que presenta signos de panalización. Superficies pleurales y pericardio sin alteraciones. No se observan linfonodos mediastínicos aumentados de tamaño. Esqueleto torácico sin lesiones traumáticas ni infiltrativas evidentes. Cambios degenerativos de la columna dorsal.

Impresión diagnóstica:
Examen sin evidencias de tromboembolismo pulmonar. Enfermedad pulmonar difusa compatible con patrón de UIP. Ateromatosis aórtica y de arterias coronarias.